TC de tórax
Hallazgos: Árbol tráqueo bronquial principal permeable. Engrosamiento difuso de aspecto inflamatorio de las paredes bronquiales. Aumento del espacio retroesternal, aplanamiento del diafragma e incremento del diámetro anteroposterior del tórax, hallazgos que traducen hiperinsuflación. Leve enfisema paraseptal de predominio en el lóbulo superior derecho. Bandas atelectásicas bibasales. No se observa imágenes de condensación ni nódulos de carácter sospechoso. Superficies pleurales y pericardio sin alteraciones. Corazón de tamaño normal. Grandes vasos mediastínicos de calibre normal, marcada tortuosidad de la aorta descendente. Placas calcificadas en arco aórtico y en aorta descendente. No se observa linfonodos mediastínicos de tamaño aumentado. Esqueleto torácico sin lesiones destructivas evidentes.
Impresión: Mínimo enfisema paraseptal. Alteración difusa de la vía aérea según lo descrito. Ateromatosis aórtica.